TC de tórax
Hallazgos: Adecuada opacificación de la arteria pulmonar y de sus ramas principales, no identificando defectos de llene sugerentes de tromboembolismo pulmonar. Corazón de tamaño normal, sin signos de sobrecarga ventricular derecha. Tronco de la arteria pulmonar mide 28 mm. Aorta torácica de calibre normal en todos sus segmentos, sin alteraciones parietales significativas, con diámetro máximo de 37 mm en aorta ascendente. Normal origen de los vasos coronarios, observándose permeables en sus tercios proximales. Pericardio fino, sin derrame. Derrame pleural laminar leve izquierdo. Vía aérea central principal permeable. No se observa neumotórax. No identifico focos de condensación ni nódulos sospechosos. Engrosamientos pleuro parenquimatosos apicales bilaterales, de aspecto residual. Linfonodos mediastínicos de tamaño normal. Esqueleto torácico sin lesiones agresivas evidentes. En segmentos visibles del abdomen se identifica un pequeño cálculo calcificado renal derecho de 4 mm y una lesión cortical excéntrica renal izquierda de 14 mm de aspecto quístico.
Impresión diagnóstica: Estudio sin hallazgos sugerentes de tromboembolismo pulmonar. Leve derrame pleural izquierdo. Nefrolitiasis derecha y quiste renal izquierdo.